Tomografía computada de tórax

ANTECEDENTES CLÍNICOS: Neumonía descamativa. Se cuenta con AngioTC 08/09/2017. HALLASGOS: Árbol traqueo-bronquial permeable. No se observa imagen nodulares sospechosas. Foco de condensación de ubicación periférica de morfología triangular con base pleural, de densidad heterogénea, con centro hipodenso en el segmento basal lateral del lóbulo inferior izquierdo. Condensaciones peribroncovasculares en la língula superior, segmento basal anteromedial del lóbulo inferior izquierdo, medial del lóbulo medio y segmento posterior del lóbulo inferior derecho de menor tamaño que en examen previo. Disminución significativa del vidrio esmerilado difuso, predominando en los segmento anterior del lóbulo superior izquierdo, língula y lóbulos inferiores. Enfisema centrolobulillar leve. Resolución del neumotórax derecho. Leve derrame pleural izquierdo. Superficie del pericardio sin alteraciones. Corazón de tamaño aumentado. Coronarias con calcificaciones en sus paredes. Grandes vasos mediastínicos de calibre y trayecto normal. No se observa linfonodos mayores de 10 mm. Esqueleto óseo sin lesiones traumáticas ni infiltrativas.

Impresión:
Condensacion periférica basal lateral del lóbulo inferior izquierdo sugerente de infarto pulmonar. Focos de condensación peribroncovasculares bilaterales en disminución. Leve derrame pleural izquierdo en disminución. Resolución del neumotórax derecho. Mínimo enfisema centrolobulillar. Ateromatosis cálcica coronaria.